Hallazgos:
Examen técnicamente adecuado, con buena opacificación de la arteria pulmonar y sus ramas. No se observan defectos de llene en el árbol arterial pulmonar compatibles con trombos. Tronco de la arteria pulmonar de diámetro aumentado, mide 33 mm. Leve aumento de tamaño del corazón , con relación VD/VI < 1. Moderado derrame pericárdico. Grandes vasos mediastínicos de trayecto y calibre normales. Como variante anatómica se aprecia origen aórtico de la arteria vertebral izquierda. Se observan dos vías venosas centrales , una ingresando por la vena yugular derecha, con extremo distal en la aurícula ipsilateral, y la otra ingresando por la vena subclavia izquierda con extremo distal en vena cava superior. Tubo endotraqueal, con su extremo distal a aproximadamente 45 mm de la carina. Sonda nasogástrica con su extremo distal infradiafragmático. Resto de las porciones visibles del árbol-traqueo bronquial principal, permeables. Derrame pleural bilateral, de similar cuantía que en TC del 21.10.2013, levemente menor a izquierda. Opacidades bilaterales en vidrio esmerilado, de distribución perihiliar, con algunas áreas, en los aspectos superiores de ambos pulmones de mayor condensación, asociada a engrosamiento peribroncovascular y septal de predominio caudal. Además se identifican opacidades focales aisladas en vidrio esmerilado en los ápices de ambos pulmones. Aumento de la densidad del tejido adiposo mediastínico. Linfonodos mediastínicos menores de 10 mm, de diámetro menor. Adenopatías paracardiaca derecha, que mide hasta 6 mm de diámetro menor. Persiste aumento difuso de la densidad del tejido celular subcutáneo, de menor cuantía que en estudio previo. Esqueleto torácico sin lesiones.

Impresión:
Examen sin hallazgos sugerentes de tromboembolismo pulmonar. Signos de edema pulmonar agudo, asociado a derrame pleural bilateral. Opacidades focales aisladas en vidrio esmerilado en ambos ápices pulmonares, de aspecto indeterminado. Leve cardiomegalia asociada a moderado derrame pericardico. Signos de edema del tejido celular subcutaneo. Aumento de calibre del tronco de la arteria pulmonar, sugerente de hipertensión pulmonar.